Descripción de hallazgos: Aorta y arteria pulmonar permeables de calibre normal, permeables. Corazón aumentado de tamaño, marcapasos bicameral con electrodos en aurícula y ventrículo derechos. Calcificaciones en relación a arterias coronarias. Linfonodos mediastínicos menores de 10 mm. Árbol tráqueo-bronquial principal permeable. Pulmones bien insuflados. Condensación que compromete los segmentos superior y basales posterior y lateral del lóbulo inferior derecho, asociado a leve derrame pleural ipsilateral.
Impresión diagnóstica: Foco de condensación en lóbulo inferior derecho asociado a leve derrame pleural ipsilateral. Ateromatosis calcica coronaria.